Hallazgos: Árbol traqueobronquial principal permeable. Banda densa en bronquio fuente derecho, que corresponde probablemente a secreción. Extenso enfisema pan acinar bilateral de predominio hacia las bases, con múltiples bulas. En la base derecha se identifican algunas con contenido hidro aére, paredes engrosadas y captantes del contraste, que previamente correspondían a bulas con menor contenido líquido. Atenuación en mosaico de predominio hacia lóbulos superiores, con disminución del calibre de los vasos en las áreas de menor atenuación. Han disminuido las opacidades pulmonares en vidrio esmerilado centrolobulillares en lóbulo superior derecho. Opacidad nodular sólida de 22 mm en segmento apicoposterior del LSI sin cambios (imagen 32). Superficies pleurales y pericardio sin alteraciones. Corazón de tamaño normal con relación VD/VI mayor a 1. Calcificaciones coronarias. Aumento de calibre del tronco de la arteria pulmonar hasta 34 mm. Aorta de calibre y trayecto conservados. Leve Ateromatosis cálcica aórtica. Adenopatías subcarinales y peri esofágicas aumentadas de tamaño, hasta 12 mm.
Impresión: Severo enfisema buloso, colección hidroaérea del LID sugerente de bullas sobreinfectadas. Signos de hipertensión pulmonar. Opacidad nodular solida en LSI sin cambios. Linfonodos mediastínicos aumentados de tamaño, reactivos. Ateromatosis aorto-coronaria.